Hallazgos: Vía aérea principal permeable. Neumotórax derecho que compromete el 40% aproximadamente del volumen del hemitórax. Adherencia pleuroparequimatosa apical derecha. Tubo de pleurostomía bien situado con extremo distal en la región apical. En ambos pulmones se observan focos de atenuación en vidrio esmerilado y de condensación de distribución parcheada, de preferencia periférica. Los focos de condensación predominan en las regiones posteriores de los lóbulos inferiores. En la periferia del ápice derecho se observa una imagen cavitada grande, de 6.5 x 5.1 cm de pared anfractuosa, entre 3 y 5 mm de grosor, que se relaciona con un foco de condensación adyacente. En la región apical izquierda se observan pequeños quistes menores de 1 cm. Derrame pleural laminar derecho. Cavidades cardíacas de tamaño conservado. Grandes vasos mediastínicos de trayecto y calibre normales. Múltiples linfonodos mediastínicos levemente aumentados de tamaño, de hasta 12mm de diámetro menor. Escaso neumomediastino.
Impresión diagnóstica: Neumotórax moderado derecho con tubo de pleurostomía bien situado. Focos de vidrio esmerilado y sendas condensaciones bibasales, asociadas a imágenes quísticas pequeñas apicales izquierdas. Estos hallazgos podrían estar en contexto de una infección por germen oportunista (Pneumocystis Jiroveci?). Imagen cavitada apical derecha que puede estar en el mismo contexto infeccioso descrito. Una infección micobacteriana parece menos probable. Leve derrame pleural derecho. Leve neumomediastino.